TC de tórax
Hallazgos: Árbol traqueo-bronquial principal permeable. Divertículo traqueal a nivel de vertebra T1 - T2. No observo imágenes condensación ni nódulos sospechosos. Superficies pleurales y pericardio sin alteraciones. Corazón de tamaño normal. Grandes vasos mediastínicos de trayecto y calibre normales. Ateromatosis marginal aórtica. No se observan linfonodos mediastínicos aumentados de tamaño. Esqueleto torácico sin lesiones traumáticas ni infiltrativas evidentes. Espondilosis multisegmentaria dorsal. Fractura por aplastamiento del cuerpo vertebral de L2, impresiona secundario a osteopenia.
Impresión: Examen sin evidencias de metástasis endotorácica. Fractura por aplastamiento de L2.